Tomografía computada de tórax

Hallazgos:
Árbol traqueo-bronquial principal permeable. Nódulo traqueal en la pared anterolateral derecha, sin cambios. Bronquio traqueal derecho como variante anatómica. Enfermedad pulmonar difusa fibrosante, caracterizada por bronquiectasias y bronquiolectasias por tracción bilaterales, asociado a retículo intralobulillar y panal, de distribución peribroncovascular y con predominio en lóbulos superiores, de similar extensión que en examen previo. Áreas de vidrio esmerilado con patrón en mosaico, sin cambios. Extenso foco de condensación en el segmento apicoposterior del lóbulo superior izquierdo No se observa derrame pleural. Corazón de tamaño normal. No se observa derrame pericárdico. Grandes vasos mediastínicos de trayecto y calibre conservados. Ateromatosis calcificada aortocoronaria y de troncos supraaórticos. El tronco la arteria pulmonar mide 35 mm. Adenopatías hiliares y mediastínicas de hasta 15 mm, que impresionan de mayor número respecto a control previo. Esqueleto torácico sin lesiones destructivas. Bocio.

Impresión:
Foco de condensación del lóbulo superior izquierdo, probablemente de origen inflamatorio-infeccioso. Enfermedad pulmonar fibrosante, con patrón inconsistente con UIP, sin cambios significativos. Adenopatías hiliares y mediastínicas, inespecíficas. Dilatación de la arteria pulmonar. Ateromatosis aortocoronaria. Bocio.